TC de tórax

Hallazgos:
Examen limitado por artefacto de movimiento respiratorio. En estas condiciones, árbol traqueo-bronquial principal permeable, con algunas bronquiolectasias en los segmentos basales posteriores de ambos lóbulos inferiores. Escasas opacidades en vidrio esmerilado parcheadas, en la periferia del lóbulo superior derecho, língula y segmentos basales del lóbulo inferior izquierdo, posiblemente de naturaleza inflamatoria infecciosa. Atelectasia pasiva parcial del segmento superior del lóbulo inferior izquierdo. Banda atelectásica subsegmentaria en el lóbulo inferior derecho. Pequeños granulomas calcificados bilaterales. No se identifica derrame pleural ni neumotórax. Pericardio sin alteraciones. Corazón de tamaño normal. Grandes vasos mediastínicos de calibre y trayecto normales. Esqueleto torácico sin lesiones traumáticas ni infiltrativas evidentes. Catéter venoso central derecho con extremo distal en VCS. Sonda enteral con extremo distal bajo el diafragma.

Impresión:
Algunas opacidades parcheadas en vidrio esmerilado bibasales, posiblemente de naturaleza inflamatoria-infecciosa. Atelectasia hipo ventilatoria bibasal.